TC de tórax

Descripción de hallazgos:
Aorta torácica de calibre y trayecto conservados. Mide 34 mm en aorta ascendente y 24 mm en descendente. No se identifica hematoma mural .Ateromatosis calcificada parietal en arco aórtico y aorta descendente.No se observa flap de disección, tampoco úlceras parietales. Tronco de la arteria pulmonar de 26 mm de diámetro. Cámaras cardiacas de tamaño conservado, con relación VD/VI < 1. No se observan linfonodos mediastínicos aumentados de tamaño. Superficies pleurales y pericardio sin alteraciones. Árbol traqueo-bronquial principal permeable. Pequeño nódulo calcificado basal izquierdo de 5 mm. Enfisema centrolobulillar y paraseptal. Algunas bulas aisladas la mayor mide 18 mm en lóbulo superior derecho. Opacidades reticulares periféricas posteriores inespecíficas. Pequeñas bandas atelectásicas basales derecha. Incidentalmente se observa colelitiasis y un nódulo lobulado de 24 x 16mm en el aspecto posterior del segmento VII.

Impresión diagnóstica:
Ateromatosis calcificada del arco aórtico y aorta descendente. Enfisema pulmonar. Pequeñas bandas atelectásicas. Colelitiasis.